Descripción de hallazgos:
Tráquea y bronquios permeables, de calibre conservado. Parénquima pulmonar sin focos de condensación. No se observan nódulos pulmonares sospechosos. Pequeños nódulos descritos previamente no presentan variaciones. Superficies pleurales normales, sin derrame. Grandes vasos del mediastino y corazón sin cambios. Placas de ateroma en la pared aórtica y arterias coronarias. Corazón y grandes vasos sin cambios. No se observan linfonodos hiliares y mediastínicos aumentado de tamaño. Cambios quirúrgicos de resección gástrica. No se observan lesiones óseas sospechosas.

Impresión diagnóstica:
Examen sin cambios al comparar con el examen previo.